TC DE TÓRAX
HALLAZGOS: Tráquea y bronquios principales permeables. Parénquima pulmonar bien insuflado, presentando enfisema leve de distribución preferente paraseptal y predominio en lóbulos superiores. Pequeñas opacidades nodulares centrolobulillares en lóbulos superiores con aspecto de bronquiolitis respiratoria. No se demostró alteraciones de la pleura, ni el pericardio. Corazón y grandes vasos mediastino de calibre y trayecto normal, múltiples linfonodos mediastínicos de tamaño inferior a 10 mm. Tiroides difusamente aumentada de tamaño con algunas calcificaciones.
IMPRESIÓN: Leve enfisema, signos de bronquiolitis respiratoria, que corresponden a entidades vinculadas al hábito tabáquico. Bocio difuso.